TC de tórax

Hallazgos:
Vía aérea principal permeable y de pared gruesa con escasas impactaciones mucosas en los segmentos basal de los lóbulos inferiores bilateral. Atelectasias parciales cicatriciales asociadas a engrosamiento pleural y bronquiectasas varicosas con focos de relleno alveolar, algunas de ellas con calcificaciones, en los segmentos apical y ápicoposterior de los lóbulos superior derecho e izquierdo respectivamente. Atelectasias parciales cicatriciales con bronquiectasias cilíndricas en el segmento anterior del lóbulo superior derecho y la língula y otras atelectasias subsegmentarias en el segmento basal posterior del lóbulo inferior derecho. Enfisema centroacinar confluente y paraseptal sustancial bilateral y de predominio en lóbulos superiores. Bula de 32 mm en el segmento anteromedial del lóbulo inferior izquierdo. No se observan nódulos pulmonares sospechosos. Grandes vasos mediastínicos de trayecto y calibre conservado. Corazón de tamaño normal, pericardio sin alteraciones. Linfonodos hiliares y mediastínicos de tamaño normal. Lesión hiperdensa de bordes lobulados de 29 x 23 mm en el espesor de la mama izquierda con linfonodos prominentes axilares ipsilaterales Nódulos hipodensos tiroideos bilaterales. Espondilosis dorsal multisegmentaria. No se observan lesiones traumática ni infiltrativas en el esqueleto torácico.

Impresión:
Examen sin signos de diseminación intratorácica. Cambios de aspecto cicatriciales pleuropulmonares con bronquiectasias varicosas bilaterales, concordantes con antecedente de tuberculosis. Enfisema pulmonar bilateral. Lesión sólida mamaria izquierda, se sugiere estudio complemetario.